Informe de TC de tórax

Descripción de hallazgos:
Árbol tráqueo-bronquial principal permeable. Tubo traqueal a 5,4 cm de la carina. Grandes vasos mediastínicos de trayecto y calibre normal. Pulmones bien insuflados. Opacidad nodular en el segmento medial del lóbulo medio. Nódulos calcificados menores a 2 mm en segmento lateral del LM y en la región subpleural del segmento basal posterior del LID. Leve enfisema pulmonar centroacinar. Derrame pleural izquierdo asociado a condensación atelectásica en el segmento posterior del lóbulo inferior izquierdo. No se observa linfonodos mediastínicos aumentados de tamaño. Corazón de tamaño normal. Calcificaciones aórticas. Aplastamiento vertebral dorsal de T7 y T10. Sonda enteral en estomago. IMPREESION DIAGNOSTICA: Derrame pleural izquierdo leve y leve atelectasia pasiva asociada al derrame. Enfisema pulmonar. Aplastamiento vertebral de T7 y T10.